Tomografía computada de tórax
Hallazgos: Adecuada opacificación de la arteria pulmonar hasta sus ramas segmentarias, sin evidenciar la presencia de defectos de llene intraluminales sugerentes de trombos. Tronco de la arteria pulmonar de tamaño adecuado. Cavidades cardiacas de tamaño normal, con relacion VD/VI inferior a 1. No se observa derrame pericardico. Grandes vasos mediastínicos de trayecto y calibre normal. Árbol tráqueo-bronquial principal izquierdo permeable. Secuelas de neumonectomía total derecha con elementos de sutura en pequeño remanente de bronquio fuente derecho y ascenso hepático que ocupa casi todo el hemitórax derecho. Pulmon izquierdo regularmente insuflados, sin focos de condensación ni nódulos. Derrame pleural apical derecho de leve cuantia. No se observa linfonodos mediastínicos aumentados de tamaño. Hernia hiatal por deslizamiento.
Impresión diagnóstica: Examen negativo para TEP. Cambios postquirúrgicos de neumonectomia derecha. Derrame pleural laminar derecho.